Tomografía computada de tórax
Antecedentes clínicos de síndrome miasteniforme . Hallazgos. Tráquea y bronquios de calibre normal, permeables. Leve engrosamiento de las paredes bronquiales. Leve ascenso del hemidiafragma derecho. Vena densa en ambos lóbulos superiores, determinado por fenómenos de enfisema. No se identifican áreas de condensación. Nódulo en vidrio esmerilado de 9 mm en el lóbulo superior derecho, sin áreas sólidas. Pequeño nódulo apicoposterior del lóbulo superior izquierdo de 2 mm y granuloma calcificado en el lóbulo inferior izquierdo. No hay evidencias de derrame pleural. Corazón de tamaño normal. Calcificaciónes en arterias coronaria, mayores en DA. Escaso líquido pericárdico Arteria pulmonar de calibre normal. Aorta de calibre trayecto normales, con placas ateroma calcificadas aisladas en aorta descendente retrocrural. Calcificación parietal densidad del tronco braquiocefálico. Tronco vasculares supraaórticos de calibre normales. No se identifican adenopatías en mediastino. No se observan procesos expansivos relación al timo, el que presenta transformación adiposa prácticamente completa. No hay evidencias de lesiones óseas destructivas. Leves cambios degenerativos de la columna dorsal. Nódulo suprarrenal izquierdo que probablemente corresponda a adenoma. Mide 16 mm.
Impresión diagnóstica: Trazas de enfisema pulmonar bilateral. Nódulo en vidrio esmerilado en el lóbulo superior derecho, indeterminado. Moderadas calcificaciones en arterias coronarias. Leve ateromatosis cálcica aórtica y del tronco braquiocefálico. Probable adenoma suprarrenal izquierdo.